Tomografía computada de tórax
Antecedentes: Neumonía multilobar. Fibromialgia. Se cuenta con tomografía del 20/06/2019 para comparar (hace 4 días).
Descripción de hallazgos: Árbol traqueobronquial principal permeable. Respecto a examen previo existe significativa disminución de la ocupación del espacio aéreo de los segmentos segmento anterior del lóbulo superior izquierdo y língula, persistiendo algunas áreas de vidrio esmerilado e imágenes de condensación subpleurales en el aspecto posterior del lóbulo superior. El foco de condensación del lóbulo inferior izquierdo persiste prácticamente sin cambios. El bronquio para el lóbulo inferior izquierdo se observa permeable. Se ha agregado un pequeño foco de vidrio esmerilado en segmento apical. Todos los anteriores focos de vidrio del LSD se han resuelto. Han disminuido las bandas atelectásicas en LM y lóbulo inferior derecho. El nódulo sólido redondeado y bien definido en el plano de la cisura izquierda muestra aumento significativo de diámetro, mide actualmente 27 mm (antes 20 mm), lo que traduce su probable etiología inflamatoria infecciosa. También ha aparecido un pequeño nódulo de 5 mm en el lóbulo medio, donde antes era visible una banda atelectásica. Persiste el leve derrame pleural bilateral, que ha aumentado levemente. Pericardio, sin cambios. Corazón de tamaño normal. Grandes vasos mediastínicos de calibre conservado. Tronco de la arteria pulmonar 29 mm. Linfonodos mediastínicos menores de 10 mm. Linfonodo periesofágico de 7 mm, sin cambios. Esqueleto torácico sin lesiones agresivas evidentes.
Impresión diagnóstica: Control de neumonía multilobulada, con significativa resolución de los focos de condensación del lóbulo superior izquierdo y língula. Persiste sin cambios significativos en compromiso lobar inferior izquierdo. Se han resuelto la mayoría de los pequeños focos de esmerilado del lóbulo superior derecho. Nódulo pulmonar izquierdo de posible origen inflamatorio infeccioso, dado su evolución. Leve derrame pleural bilateral. Resto sin cambios..